Informe de TC de tórax
Descripción de hallazgos: Árbol traqueo-bronquial principal permeable. Atelectasias lingular inferior y de los segmentos basales de ambos lóbulos inferiores. Engrosamiento septal liso bilateral de los segmentos pulmonar visibles. Nódulos pulmonares derechos calcificados, de aspecto benigno. Leve derrame pleural bilateral. Corazón desplazado hacia anterior por hernia hiatal, con cardiomegalia a expensas de crecimiento biauricular. Derrame pericárdico leve. Grandes vasos mediastínicos de trayecto y calibre normales. Placas calcificadas e hipodensas de la aorta torácica. No se observan linfonodos mediastínicos aumentados de tamaño. Cambios degenerativos de la columna dorsal. No se observan lesiones óseas de aspecto agresivo. Esófago dilatado, con sonda enteral en su interior, con extremo distal aparentemente intragastrico. Hernia hiatal descrita en estudio contemporáneo.
Impresión: Atelectasias bibasales y lingular inferior. Signos de congestión pulmonar. Derrame pleural bilateral leve. Leve derrame pericárdico. Cardiomegalia a expensas de dilatación biauricular. Ateromatosis aórtica